Informe de TC de tórax
Hallazgos: Vía aérea principal permeable. Condensación y atelectasia parcial de los lóbulos inferiores. Banda atelectásica en el lóbulo superior izquierdo. Engrosamiento septal y del intersticio axial bilateral, de predominio central. Algunos nódulos pulmonares bilaterales menores de 6 mm, varios de ellos calcificados. Moderado derrame pleural bilateral. No se observa neumotórax. Grandes vasos mediastínicos de calibre conservado. Corazón de tamaño normal. Linfonodos axilares, supraclaviculares, mediastínicos, paratraqueales superiores e inferiores, prevasculares, subaórticos, subcarinales, paraesofágicos, paracardíacos derechos e hiliares bilaterales aumentados de tamaño, los de mayor tamaño en las regiones axilares de hasta 24 mm. Imagen esclerótica en el aspecto anterior de la 7° costilla derecha, que pudiera corresponder a secuela traumática.
Impresión: Adenopatías supraclaviculares, mediastínicas e hiliares bilaterales. Condensación y atelectasia parcial de los lóbulos inferiores. Aumento de grosor del intersticio que puede ser inflamatorio, infiltrativo o por edema. Moderado derrame pleural bilateral.